Informe de TC de tórax

Hallazgos:
Tráquea y bronquios fuentes de trayecto y calibre conservado, permeables. No se evidencian linfonodos mediastínicos, hiliares ni axilares mayores de 10 mm. Se observan algunos pequeños linfonodos calcificados mediastínicos. Corazón de tamaño conservado, sin signos de derrame pericárdico. Grandes vasos sin alteraciones significativas, evidenciándose pequeñas placas ateromatosas calcificadas en el cayado. Dilatación de la vena ácigos, la cual se encuentra permeable, alcanzando 14 mm, secundario a interrupción de la vena cava inferior visible en los cortes tomográficos bajos. Hernia hiatal gigante, con ascenso de prácticamente todo el estómago y parte del páncreas, alcanzando diámetros axiales máximos de 9.5 X 13.5 cm, sin signos de complicación. Volúmenes pulmonares levemente disminuídos, con distorsión de su arquitectura con extensas áreas de reticulación y escasas áreas de panal de distribución difusa, de localización preferentemente subpleural asociado a bronquiectasias y bronquiolectasias por tracción. Enfisema de distribución centroacinar y paraseptal de predominio hacia los vértices pulmonares. No se identifican áreas de opacidades en vidrio esmerilado, focos de condensación ni masas intraparenquimatosas. Nódulo pulmonar de naturaleza indeterminada en segmento posterior del lóbulo pulmonar superior derecho, que mide 9 mm. No hay signos de neumotórax ni derrame pleural. Marcada acentuación de la xifosis dorsal. Clips quirúrgicos visibles en lecho vesicular.

Impresión:
Enfisema pulmonar Nódulo pulmonar derecho de naturaleza indeterminada Hernia hiatal gigante sin signos de complicación. Interrupción vena cava inferior, variante anatómica.